Descripción de hallazgos:
Cambios cicatriciales en ambos lóbulos superiores. No se observan focos de condensación o nódulos sospechosos. Impactación mucosa de la vía aérea en el lóbulo superior izquierdo, en relación al área cicatricial visible. No se observa derrame pleural. Grandes vasos de trayecto y calibre conservado. Corazón de tamaño normal. Pericardio sin alteraciones. Linfonodos hiliares y mediastínicos de tamaño normal. No se observan lesiones óseas destructivas. En particular en esternón no se reconocen alteraciones.

Impresión:
Cambios cicatriciales en los lóbulos superiores.